TC de tórax

Hallazgos:
Árbol traqueo-bronquial principal permeable. Pequeños nodulos pulmonares calcificados de aspecto benigno. No se observa focos de condensación ni nódulos sospechosos. Corazón de tamaño normal. Grandes vasos supraaórticos de trayecto y calibre normal. No se observa adenopatías mediastínicas, hiliares ni axilares. Esqueleto torácico sin lesiones traumáticas ni destructivas. Reservorio de quimioterapia con extremo distal en vena cava superior. Pequeño nódulo hipodenso en lóbulo tiroideo izquierdo, sin cambios.

Impresión:
Examen sin signos de diseminación torácica.